DESCRIPCIÓN DE HALLAZGOS:
Árbol traqueo bronquial principal permeable. Grandes vasos mediastínicos de trayecto normal. Aumento del calibre de la arteria pulmonar que mide 33 mm, sin variación respecto a examen previo. Pulmones adecuadamente insuflados. Masa pulmonar en segmento posterior de lóbulo inferior derecho sin cambios de tamaño respecto a estudio previo (39 x 19 mm). Nódulo de 3 mm en el segmento posterior del lóbulo superior derecho. Nódulo sólido de 4 mm en relación a la cisura menor. Ambos nodulos han experimentado discreto aumento de tamaño al comparar con examenes previos. No se observa derrame pleural ni neumotórax. No se observan linfonodos mediastínicos aumentados de tamaño. Corazón de tamaño normal. Mínimo derrame pericárdico. Catéter de quimioterapia con extremo distal en vena cava superior. Lesiones óseas blásticas costales esternales y de cuerpos vertebrales sin variación.

IMPRESIÓN DIAGNÓSTICA:
Control de enfermedad neoplásica diseminada, sin variaciones significativas respecto a control previo. Pequeños nodulos pulmonares en las localizaciones descritas, los que han aumentado de tamaño.